TC de tórax

Hallazgos:
Arbol tráqueo bronquial principal permeable. Pulmones sin imágenes de condensación. No se observa nódulos pulmonares de carácter sospechoso. Superficies pleurales y pericardio sin alteraciones. Corazón de tamaño comentado por leve dilatación de la aurícula izquierda. Calcificaciones en el plano valvular aórtico y las arterias coronarias. Grandes vasos mediastínicos de trayecto y calibre normales. Algunas placas de ateroma parcialmente calcificadas aórticas y en troncos supraaórticos. No se observa adenopatías. Esqueleto torácico sin lesiones infiltrativas evidentes. Cambios degenerativos vertebrales multisegmentarios. Fracturas de aspecto antiguo costales izquierdas y en el cuerpo vertebral de L1. Hernia diafragmática posterolateral derecha, con contenido adiposo. Glándula tiroides heterogénea, con nódulos hipodensos.

Impresión diagnóstica:
Ateromatosis aortocoronaria. Nódulos tiroideos.